Tomografía computada de tórax
Descripción de hallazgos: Artefacto de movimiento respiratorio y pulmones poco insuflados. No se identifican en este contexto imágenes de condensación ni nódulos sospechosos. Opacidades en vidrio esmerilado difuso bilateral algo mayor en regiones posteriores y asociado a engrosamiento liso de los septos. Moderado derrame pleural bilateral, levemente mayor a izquierda y con componente intercisural, con densidad líquido y sin signos de loculación. Atelectasias subsegmentarias en ambos lóbulos inferiores. Pericardio fino, sin derrame. Corazón con dilatación de ambas aurículas e imagen hipodensa en orejuela izquierda de 16 x 13 mm, sugerente de un trombo. Calcificaciones en vasos coronarios y en el plano valvular aórtico. Aorta torácica de calibre normal, con placas ateromatosas mixtas. Troncos supraaórticos permeables y de calibre conservado, también muestran placas ateromatosas , siendo mayores en arteria subclavia izquierda. Tronco de la arteria pulmonar de calibre normal, mide 26 mm. Linfonodo mediastínicos menores de 10 mm. Esqueleto torácico sin lesiones agresivas evidente. Secuelas de fracturas de arcos costales anteriores izquierdos, con un pequeño puente óseo entre dos de ellas. Hernia hiatal por deslizamiento.
Impresión: Moderado derrame pleural bilateral. Signos de congestión pulmonar. Crecimiento de ambas aurículas, con imagen sugerente de trombo en orejuela izquierda. Ateromatosis aorto coronaria y de vasos supraaórticos. Hernia hiatal.